TC DE TÓRAX
HALLAZGOS: Árbol tráqueo-bronquial principal permeable. Secreciones en bronquio fuente izquierdo. Grandes vasos mediastínicos de trayecto y calibre normal. Tronco de arteria pulmonar de calibre normal, mide 26mm. Arterias bronquiales dilatadas. Enfisema centrolobulillar y paraseptal, de predominio en ambos lóbulos superiores. Lobectomía superior derecha. Masa pulmonar, de base pleural, ubicada en el segmento superior del LID, de 31 x 69mm, que infiltra la cortical del 4° cuerpo vertebral, parte de la apófisis transversa y la 4° costilla (cabeza y cuello), insinuándose en el canal raquideo. La masa invade también las partes blandas de la pared torácica a este nivel. La lesión está irrigada por la arteria bronquial derecha dilatada. No se observa derrame pleural. No se observa linfonodos mediastínicos aumentados de tamaño. Corazón de tamaño normal. No se observa derrame pericárdico.
IMPRESIÓN: Masa pulmonar de aspecto neoplásico, con invasión de la pared torácica subyacente. Enfisema pulmonar.